Descripción de hallazgos: Arbol tráqueo bronquial principal permeable. No se observa foco de condensación. Leve enfisema centro lobulillar sin cambios respecto a examen previo. Opacidades reticulares, bronquiectasias y atelectasias subsegmentarias en lóbulo medio, de aspecto cicatricial, ya descrita en examen previo. Superficies pleurales y pericardio sin alteraciones. Corazón de tamaño normal. Ateromatosis cálcica de coronarias. Catéter con reservorios en pared torácica derecha, con extremo distal a nivel de vena cava superior. Grandes vasos mediastínicos de calibre y trayecto normal. No se observa linfonodos mediastínicos aumentados de tamaño. Esqueleto torácico sin alteraciones.
Impresión: Examen sin cambios significativos respecto a TC previa.